INFORME DE TC DE TÓRAX
HALLAZGOS: Árbol traqueo bronquial principal permeable, de calibre conservado. Parénquima pulmonar de estructura normal, sin focos de condensación. Se observa un pequeño nódulo calcificado ubicado en el segmento lateral del lóbulo medio, adyacente a al cisura mayor, que mide 4 mm. Se observa derrame pleural. Grandes vasos de trayecto conservado. La aorta ascendente mide 22 mm y la descendente 19 mm. El tronco de la arteria pulmonar mide 22 mm. El corazón es de tamaño normal. Pericardio sin alteraciones. Linfonodos mediastínicos, hiliares y parietales conservados.
IMPRESIÓN DIAGNÓSTICA: Examen sin hallazgos de significado patológico.